Informe de TC de tórax

Hallazgos:
Los infiltrados pulmonares visualizados en examen previo del 21 de mayo no presentan cambios significativos, persistiendo las condensaciones, extenso compromiso en vidrio esmerilado, engrosamiento septal y opacidades nodulares. Paredes bronquiales de grosor en rangos normales. Corazón difusamente aumentado de tamaño. Ateromatosis aórtica. No se observan linfonodos mediastínicos aumentados de tamaño. Vía venosa con extremo en vena innominada. Mínimo neumotórax derecho residual.